Informe de TC de tórax

Descripción de hallazgos:
Examen técnicamente limitado, por regular opacificación de la arteria pulmonar y sus ramas. No se observan defectos de llene en el árbol arterial pulmonar compatibles con trombos. Tronco de la arteria pulmonar mide 36 mm. Cámaras cardíacas de tamaño aumentado, con relación VD VI menor a 1. Aorta de trayecto y calibre conservado. No se observa linfoma mediastínicos aumentado de tamaño. Superficies pleurales y pericardio sin alteraciones. Árbol traqueo bronquial principal permeable. Pulmones sin imágenes de condensación ni nódulos sospechosos. Opacidades en vidrio esmerilado bilateral y leve engrosamiento septal liso. Esqueleto torácico sin lesiones traumáticas ni destructivas. Signos de daño hepático crónico, esplenomegalia y ascitis moderada.

Impresión:
Examen sin evidencia de tromboembolismo pulmonar. Signos de edema pulmonar. Cardiomegalia. Dilatación del tronco de la arteria pulmonar.